Tomografía computada de tórax

Hallazgos:
Árbol tráqueo-bronquial principal permeable. Múltiples bulas de predominio basal y periférico, de hasta 90 mm de diámetro. Hacia la región postero basal derecha, se observa algunas bulas de paredes engrosadas y con contenido hipodenso, formando niveles hidroaéreos. No se observa derrame pleural. Grandes vasos mediastínicos de trayecto y calibre normal. Ateromatosis aórtica y de arterias coronarias. No se observa linfonodos mediastínicos aumentados de tamaño. Algunos linfonodos subcarinales e hiliares derechos calcificados. Corazón de tamaño normal. Cambios degenerativos en columna dorsal.

Impresión diagnóstica:
Enfermedad bulosa de predominio basal y periférico, con signos de infección en la base derecha. Ateromatosis aórtica y de arterias coronarias